TC de tórax
Hallazgos: Árbol traqueo-bronquial principal permeable. Se mantiene la disminución de calibre del bronquio principal derecho, en relación a masa del lóbulo inferior derecho, que es de similar tamaño y características. Ha disminuido casi completamente el foco de relleno alveolar del lóbulo superior derecho y se ha resuelto el del segmento apicoposterior de lóbulo superior izquierdo. No se observa derrame pleural. Atelectasias subsegmentarias bibasales, sin cambios. Enfisema pulmonar centrolobulillar confluente. No se observa derrame pleural. Corazón de tamaño normal. Pericardio sin alteraciones. Ateromatosis aórtica y coronaria y de vasos supraaórticos. Adenopatías mediastínicas sin variaciones, la de mayor tamaño medible de 13 mm paratraqueal inferior izquierda. Sin lesiones óseas destructivas. Calcificación puntiforme en el seno renal izquierdo.
Impresión: Masa de aspecto neoplásico del LID, que comprime el bronquio principal, sin cambios. Resolución casi completa de la condensación del lóbulo superior derecho. Resto del examen sin cambios significativos.